INFORME DE TC DE TÓRAX

HALLAZGOS:
Árbol traqueo-bronquial principal permeable. Placas cálcicas en tráquea y bronquios fuentes. Se observa opacidades nodulares, siendo la mayor de 8 mm (imagen 224) asociadas a opacidad en vidrio esmerilado circundante de distribución peribroncovascular en LID. Algunas lesiones quísticas en pulmón derecho, la mayor se ubica en LID y mide 6 mm. compatibles con enfisema. Nódulo sólido calcificado de 3 mm (imagen 90) en segmento ápico-posterior de LSI, benigno. Nódulo sólido de 9 mm (imagen 130) de bordes irregulares, con calcificación central, en segmento posterior de LSD, benigno. Nódulo triangular de 4 mm (imagen 217), en segmento basal medial de LID, benigno. Engrosamiento pleural focal en relación a región posterior de segmento apical del LSD. Resto de superficies pleurales y pericardio sin alteraciones. Corazón de tamaño normal. Grandes vasos mediastínicos de trayecto y calibre normales. Ateromatosis cálcica de arco aórtico y vasos supra-aórticos. Índice de calcio coronario de 0 UA. No se observan linfonodos mediastínicos aumentados de tamaño. Osteofitos prominentes en región dorsal media. Resto de esqueleto torácico sin lesiones traumáticas ni infiltrativas.

IMPRESIÓN:
Opacidades nodulares peribroncovasculares asociado a vidrio esmerilado en el LID, impresionando como primera posibilidad ser de origen inflamatorio-infeccioso. Pequeño nódulo en el lóbulo inferior izquierdo inespecífico. Leve enfisema. Ateromatosis cálcica aórtica y de vasos supra-aórticos.